Informe de TC de tórax
Hallazgos: Examen técnicamente adecuado, con buena opacificación de la arteria pulmonar y sus ramas. No se observan defectos de llene en el árbol arterial pulmonar compatibles con trombos. Tronco de la arteria pulmonar de 21 mm de diámetro. Crecimiento de las cámaras cardíacas derechas. Grandes vasos mediastínicos sin alteraciones. No se observan linfonodos mediastínicos aumentados de tamaño. Leve derrame pleural izquierdo. Árbol traqueo-bronquial principal permeable. Sin imágenes de condensación ni nódulos. Atelectasia del segmento basal lateral del lóbulo inferior derecho, y otras lineales en lóbulo inferior derecho y língula. Pequeño quiste menor de 10 mm en el segmento superior del lóbulo inferior derecho. Esqueleto torácico sin lesiones traumáticas ni infiltrativas evidentes.
Impresión: Examen sin evidencias de tromboembolismo pulmonar. Atelectasias del lóbulo medio derecho y língula. Leve derrame pleural izquierdo